Informe de TC de tórax
Descripción de hallazgos: Sonda en enteral con su extremo distal en estomago Tubo endotraqueal insinuado hacia bronquio principal derecho. Tráquea de calibre conservado hasta la carina. Disminución brusca de calibre del bronquio principal derecho de 5 mm de longitud, observándose de calibre normal y permeable hacia distal sin gas peribronquial. Contenido denso en la salida del bronquio para el lóbulo inferior izquierdo Esófago de calibre conservado. Tubo de drenaje pleural que ingresa por el VII espacio intercostal derecho con su extremo distal en relación al segmento apical del lóbulo inferior ipsilateral. Arco aórtico de calibre conservado con múltiples placas de ateromatosis cálcica que se extienden por la aorta descendente. Tronco de arteria pulmonar y vasos supraaorticos de calibre conservado. Estructuras vasculares mediastínicas en línea media Leve neumotórax bilateral, mayor a derecha asociado a neumomediastino. Parénquima pulmonar con múltiples focos de relleno alveolar bilaterales que predominan hacia las bases Leve derrame pleural izquierdo. Fractura del 3°, 4° y 5° arco costal izquierdo con cabalgamiento del rasgo de fractura del 4 arco. Fractura desde el 2° al 6° arco costal derecho. Extenso enfisema de partes blandas región cervical, tórax, abdomen y porción visible de extremidades superiores. En los cortes abdominales altos se observa leve cantidad de ascitis con leve cantidad de material espontáneamente hiperdenso
Impresión diagnóstica: Múltiples focos de condensación bilaterales Leve neumotórax bilateral y neumomediastino. Disminución brusca de calibre de bronquio principal derecho. ¿Lesión bronquial?­ Tapón mucoso en el origen del bronquio para el lóbulo inferior izquierdo Extenso enfisema de partes blandas Fracturas costales bilaterales segun lo descrito Leve ascitis con componente hematico